Tomografía computada de tórax

Hallazgos:
Tráquea y bronquios permeables, de calibre conservado. Granuloma en el lóbulo superior izquierdo. Nódulo de 5 mm en el segmento basal anterior del lóbulo inferior derecho. Nódulo de 2 mm en el segmento basal lateral del lóbulo inferior izquierdo. No se observan focos de condensación. Engrosamiento nodular pleural aislado en la región posterior en relación al lóbulo inferior izquierdo. Grandes vasos de trayecto y calibre normal. Corazón de tamaño normal. Linfonodos mediastínicos sin alteraciones. No se identifican lesiones óseas.

Impresión:
Pequeños nódulos pulmonares de naturaleza indeterminada.